TC de tórax

Descripción de hallazgos:
Árbol traqueo-bronquial principal permeable No se identifican focos de condensación ni nódulos pulmonares de aspecto sospechoso. Pequeños granulomas calcificados. Atelectasias subsegmentarias en língula, lóbulo medio y lóbulo inferior izquierdo. Bronquiectasia cilíndrica en segmento superior del lóbulo inferior izquierdo con imagen de bronquiolito en su interior. Discreto retículo en lóbulo inferior derecho, en relación a los cambios degenerativos osteofíticos. No se observa derrame pleural. Pericardio sin alteraciones. Corazón de tamaño normal. Grandes vasos mediastínicos de calibre y trayecto normales. Tenue placa calcificada en arco aórtico. Tronco vasculares supraaórticos permeables. Pequeña placa calcificada en el tronco braquiocefálico, no significativa. No se observan linfonodos mediastínicos ni hiliares aumentados de tamaño. Esqueleto torácico sin lesiones óseas destructivas evidentes.

Impresión:
Control Ca de endometrio, sin evidencias de diseminación torácica. Bronquiectasias en el lóbulo inferior izquierdo. Leve ateromatosis aórtica y de troncos supraaórticos.